INFORME DE TC DE TÓRAX
HALLAZGOS: Tráquea y bronquios fuentes permeables. Imagen nodular endobronquial en segmento posterior del lóbulo superior derecho sin cambios. Masa pulmonar central apical derecha sin variaciones significativas respecto a examen previo. Los múltiples nódulos y masas pulmonares bilaterales no muestran cambios significativos, así como tampoco el compromiso septal nodular. Persiste derrame pleural laminar a derecha y leve a izquierda. Cambios post pleurodesis basales izquierdos. Grandes vasos mediastínicos de calibre y trayecto conservados. Corazón de tamaño normal. No se observa derrame pericárdico. Linfonodos mediastínicos sin cambios. Múltiples lesiones escleróticas en el esqueleto torácico, algunas expansivas en los arcos costales izquierdos sin cambios significativos.
IMPRESIÓN DIAGNÓSTICA: Control de neoplasia pulmonar diseminada sin variaciones significativas respecto a estudio previo.